Informe de TC de tórax

Hallazgos:
Se logra adecuado contraste a nivel de arteria pulmonar y ramas segmentarias. Se observa defecto de llene en rama de segmento anterior de lóbulo superior derecho de arteria pulmonar, compatible con trombo. Arteria pulmonar a nivel de la bifurcación de calibre normal, mide 26 mm. Cámaras cardiacas de tamaño normal, sin desviación de septo y con relación VD/VI menor a 1. Árbol tráqueo-bronquial principal permeable. Grandes vasos mediastínicos de trayecto y calibre normal. Se observa condensación bilateral de segmentos basales, asociado a leve derrame pleural bilateral. No se observan imágenes nodulares. No se observa linfonodos mediastínicos aumentados de tamaño. Nódulo hipodenso tiroideo derecho de 0.6 cm. Tubo enteral, con extremo distal en estomago.

Impresión:
Signo de tromboembolismo pulmonar de rama de segmento anterior de lóbulo superior de pulmon derecho sin signos de sobrecarga del ventrículo derecho. Condensasión bibasal asociado a leve derrame pleural. Pequeño nódulo tiroideo derecho.